TC de tórax

Hallazgos:
Prótesis aórtica a nivel de aorta torácica ascendente sin evidencias de extravasación del medio de contraste a nivel de la anastomosis. Hematoma periaórtico y periprotésico sin cambios con respecto a examen previo. La burbuja antes descrita en ella ya no esta presente. Derrame pericárdico de cuantía importante, no visible en examen previo. Flap de disección aórtica sin cambios con respecto a examen previo. El derrame pleural derecho y la condensación asociada ha disminuido de cuantía. El derrame pleural ha aumentao a izquierda (ocupa todo el hemitórax), y provoca atelectasia global del parénquima pulmonar. Arteria pulmonar permeable. No se observa linfonodos aumentados de tamaño. Corazón aumentado de tamaño.

Impresión:
Control de distribución aórtica torácica ascendente operada. Hematoma periprotésico sin cambios. Derrame pleural masivo izquierda con condensación de todo el campo pulmonar.